Descripción de hallazgos:
Vía aérea principal permeable. Tubo traqueal con extremo distal a 31 mm de la carina. Atelectasia completa de los lóbulos inferiores. Focos de condensación corticales bilaterales asociados a bronquiolectasias por tracción y opacidades en esmerilado, con leve respeto subpleural, que en examen de 2010 correspondían a fino retículo. Se han agregado algunas opacidades de relleno alveolar y en vidrio esmerilado peribroncovasculares en los lóbulos superiores, que pueden corresponder a edema. Moderado derrame pleural bilateral, sin signos de organización, con densidad de agua. Grandes vasos mediastínicos permeables, con algunas placas de ateroma parcialmente calcificadas aórticas. No se observa signos de sangrado activo en el tórax. No se observa trombos en las ramas principales de la arteria pulmonar. Corazón aumentado de tamaño, por dilatación de las aurículas y del VI, este último especialmente en la región apical, con adelgazamiento de la pared, de aspecto secuelar isquémico. No se observa derrame pericárdico. Calcificaciones coronarias y en el plano valvular aórtico. No se observa adenopatías. Catéter yugular derecho con extremo distal en vena cava superior. Marcapasos en hemitórax izquierdo, con extremos de electrodos en orejuela derecha y ápex ventricular derecho. Compromiso osteoblástico difuso del esqueleto torácico. Fracturas no desplazadas del tercer al sexto arcos costales anteriores izquierdos de aspecto reciente. Secuelas de fracturas costales bilaterales.

Impresión:
Moderado derrame pleural bilateral. Atelectasia completa de lóbulos inferiores. Enfermedad pulmonar difusa fibrosante con patrón inconsistente con UIP, con signos de edema sobreagregados. Ateromatosis aortocoronaria. Cardiomegalia y cambios de aspecto secuelar isquémico en VI. Fracturas costales anteriores izquierdas no desplazadas. Compromiso osteoblástico difuso de aspecto secundario.